Descripción de hallazgos: Árbol tráqueo-bronquial principal permeable. Discreto engrosamiento de las paredes bronquiales y escasas impactaciones mucosas de la vía aérea periférica. Grandes vasos mediastínicos de trayecto y calibre normales. Pequeña opacidad relleno alveolar periférica en el segmento medial del lóbulo medio. No se observa nódulos pulmonares sospechosos. Pequeña opacidad nodular alargada de 8 mm en el segmento apical del lóbulo superior derecho (imagen 53). Bandas atelectásicas en los segmentos anterior del lóbulo superior derecho y medial del lóbulo medio. Superficie pleural sin alteraciones ni derrame. No se observa linfonodos mediastínicos aumentados de tamaño. Corazón de tamaño normal. Sin derrame pericárdico. Esqueleto torácico sin lesiones traumáticas ni destructivas.
Impresión: Pequeño foco de relleno alveolar del lóbulo medio y opacidad nodular apical del lóbulo superior derecho, posiblemente de origen inflamatorio de la vía aérea distal.